Tomografía computada de tórax

Hallazgos:
Examen técnicamente adecuado, con buena opacificación de la arteria pulmonar y sus ramas. No se observan defectos de llene en el árbol arterial pulmonar compatibles con trombos. Tronco de la arteria pulmonar de 30 mm de diámetro. Relación VD/VI < 1, en rango normal. Grandes vasos mediastínicos sin alteraciones. No se observan linfonodos mediastínicos aumentados de tamaño. Corazón de tamaño normal. Árbol traqueo-bronquial principal permeable. Moderado-severo enfisema pulmonar centrolobulillar y paraseptal mayor en los lóbulos superiores, sin cambios. No se observan imágenes categóricas de condensación ni nódulos. Fenómenos hipoventilarios y bandas atelectásicas bi basales. Sonda enteral con extremo distal en cuerpo gástrico. Pequeña hernia hiatal por deslizamiento asociada engrosamiento parietal del esófago distal, sin variación significativa. Moderado neumoperitoneo.

Impresión:
Examen sin evidencias de tromboembolismo pulmonar. Aumento de calibre del tronco de arteria pulmonar. Moderado-severo enfisema pulmonar. Fenómenos hipoventilarios y bandas atelectásicas bi basales. Moderado neumoperitoneo. Engrosamiento parietal difuso esofágico de aspecto inespecifico